Descripción de hallazgos: Se logra adecuado contraste a nivel de arteria pulmonar y ramas segmentarias. No se observan defectos de llene sugerentes de trombos. Arteria pulmonar a nivel de la bifurcación de calibre normal. Cámaras cardiacas de tamaño normal, sin desviación de septo y con relación VD/VI menor a 1. Árbol tráqueo-bronquial principal permeable. Grandes vasos mediastínicos de trayecto y calibre normal. Pulmones bien insuflados. Opacidades en vidrio esmerilado bilaterales mayor a derecha, que pueden estar en contexto infeccioso. En esternón imágenes quísticas aéreas, de borde escleróticos, inespecifica. No se observa derrame pleural. No se observa linfonodos mediastínicos aumentados de tamaño. En cortes altos de abdomen, se observa cicatriz renal izquierda. Imagen exofítica redondeada de densidad 24 UH que puede corresponder a un quiste renal.
Impresión: Examen sin evidencias de tromboembolismo pulmonar. Escasas opacidades en vidrio esmerilado bilaterales que pueden estar en contexto infeccioso o bien corresponder a enfermedad pulmonar relacionada a tabaco, correlacionar con antecedentes clinicos.